TC de tórax
Descripción de hallazgos: Árbol traqueobronquial principal permeable. Pulmones hipoinsuflados. Múltiples focos de condensación bilaterales que comprometen todos los lóbulos pulmonares, periféricos y peribroncovasculares, presentes en áreas donde se observaban opacidades en vidrio esmerilado, así como en áreas de pulmón previamente sano, como se observa en el lóbulo superior izquierdo. Respecto a estudio previo hay retracción y algún grado de distorsión de la arquitectura pulmonar en relación a las opacidades pulmonares. Bullas subpleurales apicales. No se observa derrame pleural ni neumotórax. Corazón de tamaño normal. Derrame pericárdico de leve cuantía. Dilatación del tronco de la arteria pulmonar a 32 mm. Catéter venoso de inserción periférica derecho con extremo distal en vena cava superior. Aumento de tamaño de linfonodos paratraqueales anteriores, paraórticos y subcarinales respecto a estudio previo. Esqueleto torácico sin lesiones de aspecto agresivo.
Impresión: Progresión de neumonía multifocal, con elementos de organización. Signos de hipertensión pulmonar.